Tomografía computada de tórax
Descripción de hallazgos: Árbol tráqueo-bronquial principal permeable. No observo alteración de los lúmenes bronquiales. En el parénquima pulmonar se observa un nódulo de forma aplanada, de 7 mm de diámetro, con amplio contacto con la cisura menor a derecha, ubicado en el segmento lateral del lóbulo medio, hay otra imagen nodular de 2 mm, también en contacto con el plano de la cisura menor a derecha. No se observa otros nódulos pulmonares. No se observa derrame pleural. Hay numerosos linfonodos en ubicación paratraqueal inferior derecha, ninguno de los cuales supera los 10 mm de diámetro. La aorta y la arteria pulmonar presentan calibre normal. Corazón de tamaño normal. No hay alteraciones pericárdicas.
Impresión: Pequeños nódulos pulmonares a derecha, con morfología sugerente de benignidad.